TOMOGRAFÍA COMPUTADA DE TÓRAX

DESCRIPCIÓN DE HALLAZGOS:
Árbol traqueo-bronquial principal permeable. Tubo traqueal bien posicionado. Engrosamiento de septos interlobulillares y de leve aumento atenuación en vidrio esmerilado centrolobulillar, lo que se asocia a focos de condensación peribronquial de predominio central bilateral y relativamente simétrico. Moderado derrame pleural bilateral, con densidad de agua, sin signos de loculación, de mayor cuantía que en examen previo. Atelectasias pasivas subyacentes de ambos lóbulos inferiores, con broncograma mucoso a derecha con obstrucción, posiblemente por secreciones del bronquio para el lóbulo inferior derecho. Con uso de contraste. El parénquima atelectásico es heterogéneo, lo que puede sugerir algún grado de compromiso inflamatorio. Atelectasia parcial en el lóbulo medio. Quiste subpleural de 20 mm en el segmento anterior del lóbulo superior derecho. Leve derrame pericárdico. Corazón de tamaño normal. Calcificaciones en el plano valvular aórtico. Grandes vasos mediastínicos de trayecto y calibre normales. Ateromatosis aórtica. Catéteres venosos yugular y subclavio derechos, ambos con extremo distal en vena cava superior. Reservorio de quimioterapia en plano subcutáneo infraclavicular. No se observan linfonodos mediastínicos aumentados de tamaño. Sonda enteral con extremo distal infradiafragmático. Esqueleto torácico sin lesiones traumáticas ni infiltrativas evidentes. Edema de la pared torácica.

IMPRESIÓN:
Moderado derrame pleural bilateral, de mayor cuantía que en examen previo. Atelectasia en ambos lóbulos inferiores asociado al derrame, en el lóbulo inferior derecho con obstrucción del bronquio principal que impresiona dado por secreciones. No se puede descartar un compromiso infeccioso en el espesor de la atelectasia. Signos de edema pulmonar. Leve derrame pericárdico. Ateromatosis aórtica.